TC DE TÓRAX

HALLAZGOS:
Cánula de traqueostomía bien posicionada. Sonda de alimentación enteral avanzada hasta estómago. Línea venosa en vena subclavia izquierda. Árbol tráqueo-bronquial principal permeable. Grandes vasos mediastínicos de trayecto y calibre normal. Focos de condensación con broncograma aéreo de predominio lóbulos inferiores y segmento lingular, asociado a áreas de vidrio esmerilado. Derrame pleural bilateral leve a moderado. No se observa linfonodos mediastínicos aumentados de tamaño. Corazón de tamaño normal. Calcificaciones parietales aórticas y del anillo mitral Espondilosis vertebral.

IMPRESIÓN:
Patrón de relleno alveolar bilateral, que podría corresponder a una neumonía multifocal o un sindrome de distress respiratorio agudo. Derrame pleural bilateral leve a moderado.